Tomografía computada de tórax

Descripción de hallazgos:
Árbol tráqueo bronquial principal permeable. No se observa focos de condensación. Se observan dos nódulos calcificados en el lóbulo inferior izquierdo. Superficie pleural y pericardio sin alteraciones. Corazón de tamaño normal. Grandes vasos mediastínicos de trayecto y calibre normal. No se observan linfonodos mediastínicos aumentados de tamaño. Leves cambios degenerativos de la columna dorsal.

Impresión:
Nódulos pulmonares en el lóbulo inferior izquierdo de aspecto benigno. Resto del estudio sin otros hallazgos de significado patológico.